TC DE TÓRAX
HALLAZGOS: Tráquea y bronquios principales permeables. Derrame pleural bilateral, de moderada cuantía a derecha y laminar a izquierda. Pequeñas placas pleurales calcificadas a derecha. Pequeño foco de condensación periférico en el segmento lateral del LM. Condensación periférica de segmentos basales del LID. Condensación laminar en la periferia del LII. Nódulo calcificado en el segmento lingular inferior.
IMPRESIÓN: Derrame pleural bilateral, de moderada cuantía derecha leve izquierdas en último con fenómeno de atelectasia pasiva en el parénquima adyacente. Placas pleurales calcificadas a derecha ¿ exposición a asbesto? Foco de condensación en LM y LID.